Descripción de hallazgos:
Árbol traqueo-bronquial principal permeable. El foco de vidrio esmerilado en el lóbulo superior derecho es actualmente de menor densidad, tenuemente perceptible. Mínimo enfisema pulmonar. Pequeña opacidad peribronquiolar en el segmento superior de lóbulo inferior izquierdo (imagen166). Nódulo calcificado de 2 mm en el segmento basal lateral del lóbulo inferior izquierdo, benigno. No se observa nódulos sospechosos. Superficies pleurales y pericardio sin alteraciones. Corazón de tamaño normal. Grandes vasos mediastínicos de trayecto y calibre normales. Ateromatosis calcificada marginal del arco aórtico y aorta descendente. No se observa linfonodos mediastínicos aumentados de tamaño. Esqueleto torácico sin lesiones traumáticas ni infiltrativas evidentes. Reservorio de quimioterapia con extremo en vena cava superior.

Impresión diagnóstica:
Sin evidencias de diseminación torácica. Ateromatosis aórtica.